Antecedentes clínicos de sepsis sin focos. Enfisema subcutáneo en estudio. Isquemia intestinal operada. Se dispone de tomografía computada de tórax del 20 de febrero del 2019 para comparar. Hallazgos. Tráquea y bronquios de calibre normal, permeables. No se han agregado lesiones nodulares pulmonares ni áreas de condensación. Mínimo derrame en pleural bilateral en la actualidad. Resolución parcial de atelectasia bibasales. Quistes pulmonares aislados en lóbulo inferior derecho, sin cambios. Corazón de tamaño normal. Ha disminuido significativamente al derrame pleural. Arteria pulmonar dilatada de 36mm, sin variación. Persiste trombo segmentario para lóbulo inferior derecho, sin cambios. Aorta de calibre y trayecto normales. Linfonodos hiliares y mediastínicos normales. Varices periesofágicas sin cambios. Persiste catéter venoso epicutáneo derecho con extremo distal en aurícula derecha. Se ha agregado importante cantidad de gas en la pared torácica anterior y lateral derecha que compromete de plano intermuscular superficial y tejido celular subcutáneo. No se han agregado lesiones óseas destructivas.
Impresión diagnóstica: Importante cantidad de gas en plano músculo aponeurótico y tejidos subcutáneo la pared anterolateral derecha del tórax ¿infeccioso? Tromboembolismo pulmonar segmentario en lóbulo inferior derecho no recanalizado, sin cambios. Disminución significativa del derrame pericárdico. Resolución casi completa del derrame pleural libre y atelectasias bibasales. Resto sin cambios.